TC de tórax
Descripción de hallazgos: Tráquea y bronquios principales permeables. Engrosamiento bronquial, con leve dilatación bronquial basal derecha. Enfisema pulmonar apical bilateral, de predominio paraseptal. Ascenso del hemidiafragma derecho asociado a atelectasia y condensación basal. Atelectasias subsegmentarias basales bilaterales. Pequeños nódulos bilaterales, calcificados, menores de 3 mm. Quistes pulmonares aislados, de hasta 14 mm de diámetro. Derrame pleural leve, bilateral. Pericardio sin alteraciones. Corazón en el límite superior del tamaño normal. Marcapasos en pared torácica anterior izquierda, con electrodos en aurícula y ventrículo derechos. Grandes vasos mediastínicos de trayecto y calibre normales. Placas ateromatosas aórticas irregulares y una de ellas con signos de placa ulcerada en la aorta descendente (imagen 218). Aterosclerosis coronaria y de vasos supra-aórticos. Adenopatía periesofágica de 11 mm y adenopatías retrocrurales de hasta 13 mm. Adenopatía axilar derecha de 13 mm. Espondilosis dorsal multisegmentaria, sin lesiones traumáticas ni destructivas. Circulación colateral venosa por la pared torácica izquierda.
Impresión: Adenopatías retrocrurales y periesofágica. Adenopatía axilar derecha. Derrame pleural bilateral leve. Enfisema pulmonar. Ateromatosis aórtica, coronaria y de vasos supra-aórticos.